Informe de TC de tórax
Hallazgos: Árbol tráqueo-bronquial principal permeable. Nódulo de 5 mm en el segmento lingular superior (imagen 148). No se observa otros nódulos. No se identifica imágenes de condensación. No se identifica derrame pleural. Corazón de tamaño normal. Pericardio sin alteraciones. Grandes vasos mediastínicos de trayecto y calibre conservado. Placas de ateroma hipodensas aórticas y en el origen de los troncos supraaórticos. Adenopatía paratraqueal inferior derecha de 10 mm. No se observa lesiones óseas torácicas traumáticas ni destructivas.
Impresión: Nódulo pulmonar izquierdo, de naturaleza indeterminada. Adenopatía paratraqueal inferior derecha. Ateromatosis aórtica y de troncos supraaórticos.